TC de tórax

Descripción de hallazgos:
Vía aérea principal permeable. Escasos secreciones traqueales. Enfisema centrolobulillar confluente y paraseptal sustancial de predominio apical. Vidrio esmerilado homogéneo subpleural bilateral de predominio basal, sin bronquiectasias por tracción ni panal. Nódulo sólido de 6 mm del segmento lateral del lóbulo medio (Serie 2, Imagen 199) Nódulo sólido pericisural de 15 mm del segmento superior del lóbulo inferior derecho, posiblemente linfonodo intrapulmonar. Corazón de tamaño normal. No se observa derrame pericárdico. Grandes vasos mediastínicos de trayecto y calibre normal. Pequeñas calcificaciones parietales en el origen de los troncos supraaórticos y de la aorta. No se observan linfonodos aumentados de tamaño. Esqueleto torácico sin lesiones traumáticas ni estructuras. Cambios degenerativos de la columna dorsal. Muy pequeños nódulos tiroideos.

Impresión diagnóstica:
Extenso enfisema y enfermedad pulmonar difusa con predominio de vidrio esmerilado, sugerente de neumonía intersticial descamativa (DIP), en relación con hábito tabáquico. Nódulo pulmonar del lóbulo medio, se sugiere controlar en 6 meses. Ateromatosis aórtica.